Informe de TC de tórax
Descripción de hallazgos: Árbol traqueo-bronquial principal permeable. Engrosamiento concéntrico de la pared de bronquios, principalmente segmentarios bibasales. Nódulo pulmonar sólido, de 17mm de localización subpleural en el segmento superior del LII, con centro necrótico y cavitación central. Nódulo pulmonar de 13mm, también de localización subpleural, en el segmento lingular del LSI, con centro necrótico. Pequeño nódulo calcificado de 4mm en el segmento apical del LSD, de aspecto benigno. Nódulo pulmonar de 2mm en el segmento anterior del LSD, de aspecto indeterminado. Focos de condensación parchados bilaterales, de predominio basal y peribronquial. Foco de condensación en el lóbulo medio, uno de ellos con forma de cuña. Derrame pleural bilateral laminar. No se observa derrame pericárdico. Corazón levemente aumentado de tamaño. Grandes vasos mediastínicos de trayecto y calibre normales. No se observan linfonodos mediastínicos aumentados de tamaño. Linfonodos calcificados en hilio derecho. Esqueleto torácico sin lesiones.
Impresión diagnóstica: Nódulos pulmonares subpleurales con centro necrótico y cavitación central asociados a focos de condensación en lóbulo medio y bibasales de predominio peribronquial. Engrosamiento concéntrico de pared de bronquios segmentarios bibasales. Los hallazgos descritos hacen plantear el diagnóstico diferencial entre una vascutitis (granulomatosis de Wegener) versus una causa inflamatoria infecciosa (embolía séptica, infección por hongos). Correlacionar con antecedentes clínicos. Nódulo pulmonar en el segmento anterior del LSD, de aspecto indeterminado. Derrame pleural bilateral laminar.